Hallazgos:
Traquea y bronquios permeables y de calibre normal. Moderado hidroneumotórax izquierdo tabicado. Tubo de drenaje pleural ingresando por la región inferior con extremo a la altura del cayado aórtico, en íntima relación con las colecciones pleurales. En la región superior y posterior se observa solución de continuidad de la cavidad pleural con la pared torácica al igual que en la región inferior lateral, lo que

Impresión:
Condensación y disminución de volumen adyacente en el lóbulo inferior izquierdo y língula. Moderado enfisema subcutáneo. En hemitórax derecho no se observan alteraciones. Corazón de tamaño normal. Linfonodos mediastínicos de tamaño normal.